DESCRIPCIÓN DE HALLAZGOS: Examen técnicamente adecuado, con buena opacificación de la arteria pulmonar y sus ramas. No se observan defectos de llene en el árbol arterial pulmonar compatibles con trombos. Tronco de la arteria pulmonar de 25 mm de diámetro. Cámaras cardiacas de tamaño conservado, con relación VD/VI < 1. Grandes vasos mediastínicos de trayecto y calibre normales. Ateromatosis cálcica aórtica y coronaria. No se observan linfonodos mediastínicos aumentados de tamaño. Superficies pleurales y pericardio sin alteraciones. Árbol traqueo-bronquial principal permeable. Pulmones hipoinsuflados, sin nódulos sospechosos evidentes. Focos parcheados de vidrio esmerilado bilaterales de predominio periférico y posterior, algo mayores en las bases. No se identifican focos de condensación. Esqueleto torácico sin lesiones traumáticas ni infiltrativas evidentes.
IMPRESIÓN: Examen sin evidencias de tromboembolismo pulmonar. Hallazgos compatibles con neumonía viral, que en el contexto actual es altamente sugerente de infección por Covid-19. Ateromatosis aortocoronaria.